TC de tórax
Descripción de hallazgos: Examen técnicamente adecuado, con buena opacificación de la arteria pulmonar y sus ramas. Defectos de llene central y dilatación en ramas de la arteria pulmonar para ambos lóbulos inferiores, que se extienden hacia los segmentos basales de ambos lóbulos inferiores, compatibles con trombos de aspecto reciente. Tronco de la arteria pulmonar de 29 mm de diámetro. Dilatación de las cavidades derechas, con relación VD/VI que impresiona mayor a 1. No se observa derrame pericárdico. Algunas calcificaciones en vasos coronarios. Leve ateromatosis calcificada aórtica y de troncos supraaórticos. No se observan linfonodos mediastínicos aumentados de tamaño. Tráquea y bronquios principales permeables. Leve engrosamiento de las paredes bronquiales en forma difusa. No se observa imágenes de condensación. Tres nódulos sólidos entre 4 y 6 mm en língula inferior. Numerosos nódulos calcificados bilaterales. Bandas atelectásicas bilaterales mayor hacia las bases. Leve enfisema centrolobulillar bilateral y mínimo paraseptal. Ascenso del fondo gástrico hacia el tórax. Aumento de la cifosis y cambios degenerativos de la columna dorsal, con disminución de altura del aspecto anterior de un cuerpo vertebral dorsal medio. No se observan lesiones óseas infiltrativas ni destructivas. Lesión hipodensa subcapsular hepática de 16 mm, no caracterizable en este estudio.
Impresión: Tromboembolismo pulmonar segmentario bilateral de aspecto reciente, con signos sugerentes de sobrecarga ventricular derecha. Leve enfisema pulmonar bilateral. Nódulos pulmonares izquierdos, inespecíficos. Ateromatosis calcificada aortocoronaria y supra aórtica. Hernia hiatal por deslizamiento.